INFORME DE TC DE TÓRAX
HALLAZGOS: Examen técnicamente adecuado, con buena opacificación de la arteria pulmonar y sus ramas. Escasa opacificación de arterias para los segmentos basales del lóbulo inferior izquierdo y língula secundario a bajo flujo, que simula un tromboembolismo. En el resto del territorio vascular pulmonar no se observan defectos de llene. Tronco de la arteria pulmonar de 21 mm de diámetro. Dilatación del ventrículo derecho, con relación VD/VI < 1. Moderado derrame pericárdico, sin signos inflamatorios.. Aorta torácica de trayecto y calibre conservado. Placas de ateroma en la pared aórtica.. Placas de ateroma algunas de ellas calcificadas en la aorta. Catéter venoso yugular derecho con extremo distal en vena cava superior. No se observan linfonodos mediastínicos aumentados de tamaño. Árbol traqueo-bronquial principal permeable, con tubo endotraqueal a 36 mm de la carina. Cambios cicatriciales en el ápice del hemitórax derecho. Extenso enfisema pulmonar centrolobulillar. Importante disminución de la densidad en la língula y el lóbulo inferior izquierdo con disminución del calibre de la vasculatura a este nivel que puede estar dado por un enfisema más severo (panlobulillar) o una bronquiolitis constrictiva asociada. Esófago enhebrado por sonda enteral con extremo distal en estómago. Banda pleuro parenquimatosa apical derecha, de aspecto secuelar. Pequeñas bandas atelectásicas subsegmentarias de segmentos posteriores de lóbulos inferiores. Leve derrame pleural bilateral mayor a izquierda. Fractura por aplastamiento del cuerpo vertebral D8. Espondilosis multisegmentaria.
IMPRESIÓN: Examen sin hallazgos de tromboembolismo pulmonar. Moderado derrame pericárdico. Enfisema pulmonar moderado a severo y signos de severo daño pulmonar y de la vía aérea distal en el pulmón izquierdo. Leve derrame pleural bilateral. Fractura por aplastamiento del cuerpo vertebral D8. Ateromatosis de la aorta, origen de arterias coronarias y vasos supraaórticos.